Hallazgos:
Tráquea y bronquios permeables, de calibre normal. En los lóbulos superiores y menor magnitud en los inferiores, se observan opacidades en vidrio esmerilado, que por los antecedentes se sugiere un sangramiento pulmonar. Condensación con disminución de volumen en segmento basales del lóbulo inferior izquierdo. Bandas atelectásicas basales bilaterales. Leve derrame pleural derecho. En la región superior del hemitórax izquierdo se observa una imagen ovoidea densa, que se extiende hacia la región apical y se continua con una delgada de líquido denso de hasta 57 UH y sugerente de un sangramiento a este nivel. Grandes vasos de trayecto y calibre conservado. Corazón aumentado de tamaño en forma global. Prótesis valvular mitral. Ateroesclerosis aórtica y coronaria. Linfonodos mediastínicos levemente aumentados de tamaño. Suturas metálicas esternales.

Impresión diagnóstica:
Focos de vidrio esmerilado en el parénquima pulmonar sugerente de un sangramiento. Pequeña colección hemática paramediastínica izquierda. Leve derrame pleural derecho. Cardiomegalia. Prótesis valvular. Ateroesclerosis aórtica y coronaria. Linfonodos mediastínicos levemente aumentados de tamaño.